TOMOGRAFÍA COMPUTADA DE TÓRAX
DESCRIPCIÓN DE HALLAZGOS: Estudio de etapificación cáncer de colon derecho. Vía aérea principal permeable. No se observa focos de condensación. Nódulos y opacidades centrolobulillares en vidrio esmerilado en el segmento basal medial del lóbulo inferior derecho. No se observa otros nódulos pulmonares. No se identifica derrame pleural ni adenopatías. Corazón de tamaño normal. No se observa derrame pericárdico. Calcificaciones en arterias coronarias. Grandes vasos mediastínicos de calibre normal, con calcificaciones parietales aórticas. Hernia hiatal por deslizamiento, con fondo gástrico ascendido al tórax. Secuelas de fracturas costales derechas. No se observa lesiones óseas de aspecto agresivo. Hígado aumentado de tamaño, con disminución difusa de la densidad. Pequeñas calcificaciones en el lumen de la vesícula biliar. Hiperdensidad difusa de la corteza renal derecha, de la pelvis renal y del uréter a derecha, posiblemente retención de medio de contraste de examen previo. Varios nódulos sólidos agrupados en la superficie peritoneal del flanco izquierdo. Linfonodos retroperitoneales y mesentéricos de hasta 8 mm.
IMPRESIÓN: Pequeñas opacidades en vidrio esmerilado en el lóbulo inferior derecho, posiblemente inflamatorias. Ateromatosis aortocoronaria. Hernia hiatal. Hepatomegalia y esteatosis hepática difusa. Nódulos peritoneales izquierdos. Colelitiasis. Signos de nefropatía derecha.